TC DE TÓRAX

HALLAZGOS:
En el lóbulo superior derecho persisten los cambios de aspecto cicatricial asociado a dilatación bronquial en el segmento posterior. Los nódulos calcificados del segmento superior del lóbulo inferior persisten sin variaciones. En este mismo segmento se han agregado nódulos grandes que siguen el trayecto del bronquio para el segmento superior que miden 10,12 y 23 mm. Adyacente a estos nódulos se observa leve dilatación bronquial y pequeños nódulos centrolobulillares con morfología de árbol en brote. En el resto del parénquima pulmonar no se observan nódulos en partes blandas. Tráquea y bronquios principales permeables. Pequeño traqueocele superior. Grandes vasos de configuración y calibre normal. Corazón de tamaño normal. No se observan linfonodos mediastínicos o hiliares aumentados de tamaño. Glándulas suprarrenales normales.

IMPRESIÓN:
Cambios cicatriciales en el lóbulo superior derecho. Aparición de focos de ocupación del espacio aéreo de morfología nodular asociado a nódulos centrolobulillares compatible con una enfermedad infecciosa. Se sugiere descartar una reactivación de una tuberculosis.